TC de tórax

Hallazgos:
En el presente control se observa leve hidroneumotórax izquierdo, asociado a una atelectásia de segmentos basales del lóbulo inferior izquierdo y segmento inferior de la língula. Tubo de drenaje pleural ingresando por el cuarto espacio intercostal izquierdo, bien situado. Se observa escaso enfisema subcutáneo en relación al tubo. Árbol tráqueo-bronquial permeable, de calibre y trayecto conservado. Grandes vasos de tamaño y trayecto normales. La aorta ascendente mide 30 mm, la aorta descendente mide 20 mm. El tronco de la arteria pulmonar mide 23 mm. Adenopatías en la cadena mamaria interna izquierda de 8 mm de diámetro menor, sin cambios respecto de examen previo. Corazón de tamaño normal. No se observa derrame pericárdico.

Impresión:
Leve hidroneumotórax a izquierda asociado a atelectásica de los segmentos basales izquierdos.